TC DE TÓRAX

HALLAZGOS:
Árbol traqueo-bronquial principal permeable. No se observa imágenes de condensación ni nódulos pulmonares. Superficies pleurales y pericardio sin alteraciones. Corazón de tamaño normal. Grandes vasos mediastínicos sin alteraciones. Como variante anatómica se identifica origen de la arteria carótida común izquierda desde el tronco braquiocefálico. No se observa linfonodos mediastínicos aumentados de tamaño. Esqueleto torácico sin lesiones traumáticas ni destructivas evidentes. Foco esclerótico en el tercer arco costal anterior derecho, posiblemente foco de enostosis.

IMPRESIÓN DIAGNÓSTICA:
Estudio sin evidencia de metástasis de primario conocido.